TOMOGRAFÍA COMPUTADA DE TÓRAX

HALLAZGOS:
Tráquea y vía aérea central permeables. Leve engrosamiento de las paredes bronquiales en lóbulos inferiores. No hay áreas de consolidación, nódulos o masas pulmonares. Corazón de tamaño normal. Aorta presenta discreta dilatación del segmento tubular de la aorta ascendente que alcanza 36 mm, resto de calibre normal. La arteria pulmonar es de calibre conservado. No hay derrame pleural ni pericárdico. No observo adenopatías mediastínicas hiliares ni supraclaviculares.

IMPRESIÓN DIAGNÓSTICA:
Sin evidencias de focos de condensación pulmonar ni adenopatías mediastínicas. Leve dilatación de la aorta ascendente.